TC de tórax
Hallazgos: Árbol tráqueo-bronquial principal permeable. Ascenso diafragmático izquierdo. Atelectasia subsegmentaria basal izquierda. No se observan focos de condensación. Nódulo poligonal en la cisura mayor derecha con aspecto de linfonodo intrapulmonar sin cambios. No se observan nódulos sospechosos. Superficies pleurales y pericardio sin alteraciones. Grandes vasos del mediastino de calibre y trayecto conservado. Placas de ateroma en aorta y en arterias coronarias. Corazón de tamaño normal. No se observan linfonodos hiliares ni mediastínicos mayores a 10 mm. Esqueleto torácico sin lesiones destructivas. Reservorio de quimioterapia en pared torácica anterior derecha con extremo distal en aurícula derecha.
Impresión: Examen sin evidencias de diseminación intratorácica de primario conocido. Ateromatosis aortocoronaria.